Descripción de hallazgos:
Examen técnicamente adecuado, con buena opacificación de la arteria pulmonar y sus ramas. No se observan defectos de llene endovasculares en el árbol arterial pulmonar compatibles con trombos. Tronco de la arteria pulmonar de 33 mm de diámetro. Restantes vasos mediastínicos sin alteraciones. Corazón de tamaño normal. Relación VD/VI < 1. No se observa derrame pericárdico. No se observan linfonodos mediastínicos aumentados de tamaño. Árbol traqueo-bronquial principal permeable. Parénquima pulmonar sin imágenes de condensación ni nódulos. Atelectasia segmentaria basal anterior del LID. Bandas atelectásicas subsegmentarias bibasales. No se observa derrame pleural. Cambios degenerativos de la columna dorsal.

Impresión:
Examen sin evidencia de tromboembolismo pulmonar. Dilatación del tronco de la arteria pulmonar. Bandas atelectásicas bibasales.